HALLAZGOS: Traquea y bronquios principales permeables. No se observa neumotórax. Fina banda atelectásica en el segmento anterior del lóbulo superior derecho y segmento basal anterior del lóbulo inferior derecho. Han desaparecido los lóculos de hidroneumotórax visibles en control previo. Cámaras cardíacas de tamaño normal. Aorta y arteria pulmonar de trayecto y calibre normales. Linfonodos mediastínicos de tamaño dentro de rangos normales.
IMPRESIÓN DIAGNÓSTICA: Control de neumotórax derecho espontáneo. Completa resolución de los lóculos de hidroneumotórax residuales.